INFORME DE TC DE TÓRAX
HALLAZGOS: Pulmones de volumen conservado. No se observa focos de condensación. Nódulo de 3 mm. de diámetro en el segmento ápico posterior del lóbulo superior izquierdo. Nódulo de 2,4 mm. de diámetro en el segmento anterior del lóbulo superior derecho. Nódulo periférico de 3 mm. de diámetro en el segmento basal posterior del lóbulo inferior izquierdo. El árbol traqueo bronquial principal se observa permeable. Las estructuras vasculares mediastínicas no presentan alteraciones. No se observa linfonodos mediastínicos aumentados de tamaño. Calcificaciones parietales aórticas. Cámaras cardíacas de tamaño normal. No se observa derrame pleural.
IMPRESIÓN DIAGNÓSTICA: Pequeños nódulos pulmonares de naturaleza indeterminada.